Tomografía computada de tórax

Descripción de hallazgos:
Árbol tráqueo-bronquial principal permeable. Secreciones en la traquea y bronquio fuente derecho. Grandes vasos mediastínicos de trayecto y calibre normal. Pulmones bien insuflados, sin sombras de condensación. Nódulo de 2 mm en el segmento posterior del LSD. En la periferia del lóbulo medio se observan bandas lineales de aspecto residual. Bandas atelectásicas basales bilaterales. No se observa derrame pleural. Linfonodos paratraqueales aumentados de tamaño, el mayor de ellos de 13 mm, de estructura heterogénea, con centro hipodenso. Corazón de tamaño normal. Linfonodos axilares aumentados de tamaño con hilio adiposo central normal.

Impresión diagnóstica:
Adenopatías mediastínicas de aspecto neoplásico. Pequeño nódulo pulmonar derecho de naturaleza indeterminada.